HALLAZGOS:
Examen limitado parcialmente por artefacto de movimiento. Árbol traqueo-bronquial principal permeable. No se observa imágenes de condensación ni nódulos mayores de 5 mm. Superficie pleural sin alteraciones. Corazón de tamaño normal. No se observa derrame pericárdico. Grandes vasos mediastínicos de calibre normal. Aorta de trayecto tortuoso con acodadura a nivel del cayado aórtico sin determinar estenosis, sugerente de pseudocoartación aórtica. Origen de la arteria vertebral izquierda del arco aórtico, como variante anatómica. No se observa linfonodos mediastínicos aumentados de tamaño. Alambres de esternotomía continuos. Esqueleto torácico sin lesiones traumáticas ni infiltrativas evidentes.

IMPRESIÓN:
Examen sin hallazgos patológicos significativos.